TC DE TÓRAX
HALLAZGOS: Tráquea y bronquios principales permeables. En el parénquima se observa un patrón reticular de predominio periférico caracterizado por opacidades lineales subpleurales, interfases irregulares, retículo intralobulillar, aumento de densidad en vidrio esmerilado en estas mismas zonas y bronquiectasias por tracción. No se observa panalización. Estas alteraciones no tienen predominio definido y no es muy destacado en las regiones inferiores. No se observan imágenes de atrapamiento aéreo. Superficies pleurales normales. Grandes vasos de configuración y calibre conservado. Ateromatosis aórtica. Calcificaciones en el anillo valvular mitral. Linfonodos hiliares y mediastínicos de tamaño normal.
IMPRESIÓN: Hallazgos compatibles con enfermedad pulmonar intersticial difusa, sin características de una UIP. Los signos visualizados son concordantes con el diagnóstico de referencia. En el diagnóstico diferencial puede plantearse una NSIP.